Tomografía computada de tórax

Hallazgos:
Desfibrilador con extremo distal en ventrículo derecho. Suturas de estereotomía continuas, asociado a burbujas aéreas que se extienden hacia el mediastino anterior. Árbol tráqueo-bronquial principal permeable. Grandes vasos mediastínicos de trayecto y calibre normal. Arco aórtico y aorta descendente con calcificaciones parietales. Leve derrame pleural bilateral, asociado a condensaciones atelectásicas segmentarias bibasales. No se observa linfonodos mediastínicos aumentados de tamaño. Corazón de tamaño normal, asociado a leve derrame pericardico. Prótesis valvular aórtica.

Impresión diagnóstica:
Suturas de estereotomía continuas, asociado a burbujas aéreas y escasa cantidad de líquido que se extienden en el mediastino anterior de probable origen infeccioso. Leve derrame pleural bilateral, asociado a condensaciones atelectásicas segmentarias bibasales. Leve derrame pericardico Prótesis valvular aórtica. Ateromatosis aortica.